Informe de TC de tórax
Hallazgos: Tráquea y bronquios principales permeables, de calibre normal. Pulmones adecuadamente insuflados. Múltiples focos de vidrio esmerilado algunos con áreas de relleno alveolar de ubicación periférica y preibronquial y predominio en lóbulo superior derecho. Atelectasias subsegmentarias basales y en língula inferior. Sin derrame pleural ni neumotórax. No se observa linfonodos mediastínicos mayores de 10 mm. Corazón de tamaño normal. Sin derrame pericárdico. Grandes vasos mediastínicos de trayecto y calibre normal. Placas parietales calcificadas en aorta y vasos coronarios. Esqueleto torácico sin lesiones óseas traumáticas. Lesión esclerótica en pedúnculo izquierdo de T7. Hernia hiatal por deslizamiento. Incidentalmente se identifica múltiples lesiones quisticas hepáticas.
Impresión: Focos de condesaciòn con distribución similar a una neumonía organizada, hallazgo considerado típico para neumopatía Covid19. Ateromatosis aortocoronaria. Lesión esclerótica en T7. Quistes hepáticos.